TC de tórax
Hallazgos: Examen limitado por artefacto de movimiento debido a mala tolerancia a la apnea Árbol tráqueo-bronquial principal permeable, con amputación del bronquio interlobar derecho y de bronquios segmentarios basales izquierdos. Múltiples lesiones sólidas pulmonares bilaterales y pleurales a izquierda, con realce heterogéneo, algunas formando una gran masa pulmonar en ambas bases. La derecha compromete la aurícula izquierda ocupando su lumen casi en su totalidad, extendiéndose hasta la válvula mitral, asociado a dilatación de venas pulmonares, mayor a izquierda Patrón en vidrio esmerilado difuso en pulmón izquierdo, con algunos segmentos respetados Grandes vasos mediastínicos de trayecto y calibre normal, con arteria pulmonar en valor límite, de 29mm. Moderado derrame pleural a izquierda y leve a derecha. No se observa linfonodos mediastínicos aumentados de tamaño. Derrame pericárdico. Corazón de tamaño normal, con aumento de la relación entre el ventrículo derecho y el izquierdo.
Impresión diagnóstica: Extenso compromiso pulmonar bilateral, de aspecto metastásico, mayor a nivel de las bases, con extensión a aurícula izquierda y signos de hipertensión pulmonar con sobrecarga ventricular derecha Derrame pleural bilateral, moderado a izquierda y leve a derecha. Derrame pericardico.